Hallazgos:
Examen técnicamente adecuado, con buena opacificación de la arteria pulmonar y sus ramas. Ocupación arterial central con dilatación del vaso a nivel lobar, para el lóbulo superior derecho, con escaso paso del medio de contraste hacia el segmento posterior, compatible con trombo. No se observan otros defectos de llene en el árbol arterial pulmonar compatibles con trombos. Tronco de la arteria pulmonar de 28 mm de diámetro, sin cambios. Cámaras cardiacas de tamaño conservado, con relación VD/VI < 1. Pericardio sin alteraciones. Grandes vasos mediastínicos sin alteraciones. Adenopatía paratraqueal inferior derecho de 11 mm. Ha aparecido leve derrame pleural derecho. Árbol traqueo-bronquial principal permeable. Persisten sin cambios significativos los focos de relleno alveolar predominantemente periféricos, multifocales en ambos pulmones, algo más acentuado en ambas bases pulmonares. Se asocia a áreas de vidrio esmerilado con engrosamiento de septos interlobulillares con patrón de empedrado predominantemente en lóbulos superiores. Esqueleto torácico sin lesiones de aspecto agresivo.

Impresión:
Tromboembolismo pulmonar lobar agudo del lóbulo superior derecho, sin evidencias de sobrecarga ventricular. Compromiso parenquimatoso pulmonar bilateral multifocal con características altamente sugerentes de una neumopatía por COVID 19. Leve derrame pleural derecho. Resto sin modificaciones significativas.